Tomografía computada de tórax
Antecedentes clínicos: Atropello por camión, alta energia. Politraumatizado. Descartar lesiones: TEC, Torax, Abd y pelvis
Hallazgos: Vía aérea principal permeable. Pulmones poco insuflados, con artefacto de movimiento. No se observan imágenes de condensación ni nódulos sospechosos. Superficies pleurales y pericardio sin alteraciones. Grandes vasos mediastínicos de calibre conservado. Corazón aumentado de tamaño a expensas de cavidades ventriculares. No se observan linfonodos mediastínicos aumentados de tamaño. Secuelas de fractura consolidadas de 11 y 12avo arcos costales izquierdo, y del arco anterior de la quinta costilla izquierda.
Impresión: Sin evidencia de complicación traumática torácica actual, secuelas de fractura en hemitórax izquierdo. Leve cardiomegalia.